Tomografía computada de tórax

Hallazgos:
Árbol tráqueo-bronquial principal permeable. No se observan imágenes de condensación ni nódulos. Mínimo enfisema paraseptal. Fino retículo y vidrio esmerilado subpleural en los segmentos anteriores de ambos lóbulos superiores y segmento superior de la língula. Fino retículo subpleural de lóbulos inferiores. No se observan hallazgos categóricos de fibrosis en todo algunas imágenes en los días periféricas anteriores se confunden con enfisema. No se observa derrame pleural. Grandes vasos mediastínicos de trayecto y calibre normal. Corazón de tamaño normal. No se observa linfonodos mediastínicos aumentados de tamaño.

Impresión diagnóstica:
Mínimo enfisema paraseptal. Signos de enfermedad intersticial incipiente. Se sugiere control.